TC DE TÓRAX

HALLAZGOS:
Examen técnicamente adecuado, con buena opacificación de la arteria pulmonar y sus ramas. No se observan defectos de llene en el árbol arterial pulmonar compatibles con trombos. Tronco de la arteria pulmonar de 30 mm de diámetro. Cámaras cardiacas de tamaño aumentado, con relación VD/VI < 1. Se identifica trombo en aurícula izquierda de anterior por de 31 y 24 mm de diámetro. Grandes vasos mediastínicos sin alteraciones. Ateromatosis aórtica. No se observan linfonodos mediastínicos aumentados de tamaño. Superficies pleurales y pericardio sin alteraciones. Árbol traqueo-bronquial principal permeable. Engrosamiento parietal de los principales bronquios lobares bilaterales. Se identifica foco de condensación en el lóbulo superior izquierdo. Engrosamiento septal liso bilateral. Derrame pleural moderado bilateral, mayor a derecha. Esqueleto torácico sin lesiones de aspecto agresivas. Cicatrices renales derechas.

IMPRESIÓN:
Trombo en aurícula izquierda. Examen sin evidencias de tromboembolismo pulmonar. Foco de condensación en el lóbulo superior izquierdo, compatible con neumonía. Considerar lesión neoplásica dentro del diagnóstico diferencial. Controlar. Signos de congestión pulmonar. Derrame pleural moderado bilateral mayor derecho. Cardiomegalia. Ateromatosis aórtica. Cicatrices renales derechas.